TC de tórax
Antecedentes clínicos: Neoplasia de tiroides.
Hallazgos: La tráquea cervical y parte de la tráquea torácica se observa desviada a derecho y levemente disminuida de calibre por una gran masa tiroidea izquierda de 9 cm de diámetro aproximadamente con extensión intratorácica. Disminución de calibre de la vena yugular interna izquierda. Parénquima pulmonar sin focos de condensación. Bandas parenquimatosas de aspecto atelectásico basal bilateral. Nódulo de 13 mm en el lóbulo superior izquierdo, adyacente a un bronquio subsegmentario, de contornos parcialmente definidos. Se observan otros nódulos. Superficies pleurales normales. Grandes vasos del mediastino de trayecto y calibre conservado. Placas de ateroma en la pared aórtica y en arterias coronarias. Corazón de tamaño normal. No se observan linfonodos hiliares o mediastínicos aumentados de tamaño. Pequeña hernia hiatal por deslizamiento. No se observan lesiones óseas. Fractura clavícula derecha antigua. Quiste hepático y quistes renales.
Impresión: Masa tiroidea izquierda. Leve disminución del calibre de la tráquea. Nódulo pulmonar superior izquierdo de naturaleza indeterminada. Aterosclerosis aórtica y coronaria. Pequeña hernia hiatal.